TOMOGRAFÍA COMPUTADA DE TÓRAX

DESCRIPCIÓN DE HALLAZGOS:
Árbol traqueo-bronquial principal permeable. Pulmones sin imágenes de condensación ni nódulos mayores de 5 mm. Opacidades de aspecto hipoventilatorio basales posteriores bilaterales, con leve ascenso del hemidiafragma izquierdo.. Atelectasias subsegmentarias en el lóbulo medio y língula. No se observa derrame pleural. Pericardio sin alteraciones. Corazón de tamaño normal. Grandes vasos mediastínicos de trayecto y calibre normales. Placas parcialmente calcificadas en el arco aórtico. Algunos linfonodos mediastínicos e hiliares pulmonares derechos aumentados de tamaño, miden hasta 11 mm. Esqueleto torácico sin lesiones infiltrativas evidentes.

IMPRESIÓN:
Atelectasias subsegmentarias en segmento basales posteriores, lóbulo medio y língula. Ateromatosis aórtica.